Informe de TC de tórax

Hallazgos:
Estructura ósea conservada. Se observa una marcada alteración en la morfología del esternón, el cual se presenta incurvado hacia anterior, conformando un ángulo de aproximadamente 40° entre su aspecto más craneal y el más caudal, configurando una acentuada prominencia del tercio medio, existe además una inclinación del plano horizontal, con lado izquierdo más alto. Corazón y estructuras vasculares mediastínicas, sin alteraciones. Tráquea y bronquios principales permeables. No observo masas o nódulos pulmonares de aspecto sospechoso. No observo derrame pleural ni pericárdico. Remanente tímico de tamaño normal. Discreta cantidad de tejido fibroglandular en ambas regiones retroareolares con aspecto de discreta ginecomastía.

Impresión diagnóstica:
Incurvación anterior y tilt esternal según lo descrito.